Hallazgos: Se cuenta con examen previo del 23 junio 2010 para comparar. Tráquea y bronquios fuentes de trayecto y calibre conservado. No se identifican adenopatías mediastínicas, hiliares ni axilares. Corazón de tamaño normal. Aorta torácica de trayecto y calibre normal, con pequeñas placas ateromatosas calcificadas en el cayado. No hay derrame pericárdico. Volúmenes pulmonares conservados. En el segmento lateral del lóbulo medio, se observa bronquiectasia quistica aislada , cuyo lumen estaba completamente ocupado por secreciones en examen previo. Adyacente a ella se observa un pequeño nódulo pulmonar calcificado de 3 mm de diámetro y algunas imágenes lineales de aspecto cicatricial. Superficies pleurales de contornos regulares, sin signos de derrame pleural. Incidentalmente se observa pequeño nódulo hipodenso en lóbulo tiroídeo derecho, que mide 5 mm. Catéter de quimioterapia con su extremo distal en vena cava superior. Fractura del arco anterior de la sexta costilla izquierda, con callo óseo en formación.
Impresión: mucosa. Nódulo tiroídeo derecho, que se sugiere estudiar en forma dirigida.